Tomografía computada de tórax
Descripción de hallazgos: Árbol traqueobronquial principal permeable. Grandes vasos mediastínicos de calibre y trayecto normales Nódulo pulmonar sólido, ovalado, de bordes bien definidos, ubicado en el segmento lateral del LID, que ha aumentado de tamaño 7 mm. Hacia la periferia de ambos lóbulos superiores, lóbulo medio, língula y segmentos superiores de los lóbulos inferiores se identifican opacidades en vidrio esmerilado, asociadas a opacidades lineales, retículo intralobulillar y algunas bronquiolectasias por tracción, de predominio en los segmentos anteriores, sin cambios al comparar con estudio anterior.. Algunos linfonodos cisurales bilaterales de hasta 7 mm No se observa derrame pleural ni pericárdico Linfonodos mediastínicos dentro de límites normales. No se observan adenopatías hiliares. Corazón de tamaño normal. No se observan lesiones óseas destructivas.
Impresión diagnóstica: Nódulo pulmonar derecho de leve mayor tamaño en el estudio previo del año 2012. Retículo y engrosamiento intersticial en ambos lóbulos superiores, sin variaciones.